TC DE TÓRAX
HALLAZGOS: Árbol traqueo-bronquial principal permeable. No se observan imágenes de condensación. El nódulo pulmonar solido del segmento anterior del lóbulo superior izquierdo (imagen 107) ha aumentado de tamaño. Mide 8 mm y medía 5 mm. No se observan otros nódulos. Persiste compromiso pulmonar difuso, que se caracteriza por opacidades reticulares periféricas, bronquiectasias por tracción, algunas opacidades en vidrio esmerilado, e imágenes de baja atenuación principalmente en lóbulo inferior derecho, sin signos de progresión. No se observa panalización. Superficies pleurales y pericardio sin alteraciones. Corazón de tamaño normal. Grandes vasos mediastínicos de trayecto y calibre normales. El tronco de la arteria pulmonar mide 32 mm. Se observa placas de ateroma parietales aorticas. Se observa calcificaciones en arterias coronarias derecha e izquierda. No se observan linfonodos mediastínicos aumentados de tamaño. Esqueleto torácico sin lesiones traumáticas ni infiltrativas evidentes.
IMPRESIÓN: Nódulo pulmonar solido del lóbulo superior izquierdo con aumento de tamaño respecto a examen anterior. Enfermedad pulmonar intersticial sin signos de progresión. Leve dilatación del tronco de la arteria pulmonar. Ateromatosis aortocoronaria.